Hallazgos:
Arbol traqueobronquial principal permeable. Enfermedad pulmonar difusa caracterizada por opacidades reticulares con elementos de fibrosis dados por la presencia de bronquiectasias por tracción e incipiente panalizacion. En este control destaca la aparicion de extensas opacidades en vidrio esmerilado bilaterales, de distribución al azar. No se identifica derrame pleural. Grandes vasos mediastínicos de calibre conservado, con extensas placas cálcicas parietales a nivel de los vasos supraaórticos, aorta torácica, arco aórtico. Aorta ascendente discretamente dilatada, mide hasta 43 mm, sin cambios Corazón de tamaño normal, sin derrame pericárdico. Adenopatías mediastínicas pretraqueales paraaórticas mediastínicas anteriores de hasta 13 mm de diámetro menor.

Impresión diagnóstica:
Enfermedad pulmonar intersticial difusa con elementos de fibrosis, con importante aumento de opacidades difusas en vidrio esmerilado. Considerar en el diagnóstico diferencial infección por germen oportunista vs exacerbación de su enfermedad pulmonar de base. Adenopatías mediastínicas posiblemente reactivas.